TC de tórax

Hallazgos:
Árbol traqueo-bronquial principal permeable. Parénquima pulmonar sin imágenes de condensación ni nódulos mayores de 4 mm. Nódulo calcificado de 3 mm. basal izquierdo, benigno. Corazón de tamaño normal. Calcificaciones coronarias. No se observa derrame pericárdico. Grandes vasos mediastínicos de trayecto y calibre normales Algunos linfonodos hiliares y paratraqueales derechos calcificados de tamaño normal. No se observa derrame pleural. Múltiples cálculos calcificados de la vesícula biliar. Focos de adelgazamiento corticales de aspecto cicatricial e imágenes hipodensa renales izquierdas de aspecto quístico. Esqueleto torácico sin lesiones óseas destructivas. Pequeño foco enostósico del cuerpo vertebral de D4

Impresión:
Ateromatosis coronaria. Colelitiasis